TC DE TÓRAX

HALLAZGOS:
Examen técnicamente adecuado, con buena opacificación de la arteria pulmonar y sus ramas. Se observa un pequeño defecto de llene subsegmentario a nivel del segmento anterior de LSI, en su aspecto más superior. El resto de estructuras del árbol vascular se opacifica sin problemas. Tronco de la arteria pulmonar de 33 mm de diámetro. Cardiomegalia severa, con conservación de las proporciones de las cámaras cardiacas, con relación VD/VI < 1. Grandes vasos mediastínicos sin alteraciones. Adenopatías mediastínicas paratraqueales y paraaórticas. La de mayor tamaño mide 15 mm de diámetro mayor. Leve derrame pleural izquierdo. Árbol traqueo-bronquial principal permeable. Atelectasia segmentaria del lóbulo inferior izquierdo. Esqueleto torácico sin lesiones destructivas. Se identifica extenso hematoma perirrenal izquierdo.

IMPRESIÓN DIAGNÓSTICA:
Defecto de llene subsegmentario en el LSI, que puede corresponder a un tromboembolismo pulmonar. Signo de TEP crónico asociado a dilatación del tronco de la arteria pulmonar, que puede ser signo de hipertensión pulmonar. Atelectasia segmentaria del lóbulo inferior izquierdo. Leve derrame pleural izquierdo. Cardiomegalia. Extenso hematoma perirrenal izquierdo.